INFORME DE TC DE TÓRAX
HALLAZGOS: Vía aérea principal permeable. No se observa focos de condensación. Persiste sin cambios el pequeño nódulo sólido del segmento apical del lóbulo superior derecho de 4 mm, sin cambios (imagen 67). No han aparecido otros nódulos. Pequeños nódulos calcificados bilaterales, benignos. Quiste aéreo pared fina de 40 mm en la língula, sin variaciones. No se observa derrame pleural. Glándula tiroides levemente aumentada de tamaño. Grandes vasos mediastínicos de calibre normal. Corazón de tamaño normal. No se observa derrame pericárdico. No se observa lesiones óseas destructivas. Signos de gastrectomía parcial. Quiste hepático en el segmento IV de 14 mm.
IMPRESIÓN: Pequeño nódulo pulmonar del lóbulo superior derecho, de naturaleza indeterminada, sin cambios.